Tomografía computada de tórax
Hallazgos: Artefacto de movimiento respiratorio. Árbol tráqueo bronquial principal permeable. En particular, ya no se observa las secreciones del bronquio intermedio que se extendían a los bronquios segmentarios de los lóbulos medio e inferior derechos, observándose ahora totalmente permeables. Tubo traqueal a 37 mm de la carina. Escasas secreciones no oclusivas en el bronquio fuente derecho. No se observa focos de condensación. La atelectasia del lóbulo medio visualizada en el estudio previo ha remitido completamente. Tenue opacidad en vidrio esmerilado bibasales, de aspecto hipoventilatorio. Estructuras vasculares del mediastino sin cambios. No se observa linfonodos mediastínicos aumentados de tamaño. Esqueleto sin lesiones destructivas evidentes. Vía venosa con extremo distal en vena cava superior.
Impresión: Remisión completa de la atelectasia del lóbulo medio y de la obstrucción bronquial. Resto sin cambios.